Antecedentes: Ictericia obstructiva silente. Obs Neo biliopancreática
Descripción de hallazgos: Atelectasia cicatricial del lóbulo superior derecho, con agrupación de estructuras bronquiales dilatadas. Pequeña atelectasia cicatricial en el segmento superior del lóbulo inferior derecho, con bronquiectasias agrupadas y algunas calcificaciones irregulares en su espesor. Densidades lineales y calcificaciones de aspecto residual en el segmento apicoposterior de lóbulo superior izquierdo y segmento superior del lóbulo inferior izquierdo. Tráquea y bronquios principales permeables. Grandes vasos mediastínicos de trayecto y calibre normales. No se observa linfonodos mediastínicos aumentados de tamaño. Corazón de tamaño normal. Pericardio fino.
Impresión: Lesiones pulmonares cicatriciales según lo descrito